TOMOGRAFÍA COMPUTADA DE TÓRAX
DESCRIPCIÓN DE HALLAZGOS: Árbol traqueo-bronquial principal permeable. Pulmones sin imágenes de condensación ni nódulos. Atelectasias subsegmentarias bibasales. Superficies pleurales y pericardio sin alteraciones. Corazón de tamaño normal. Grandes vasos mediastínicos de trayecto y calibre normales. No se observan linfonodos mediastínicos aumentados de tamaño. Leve neumomediastino, posiblemente en un contexto posquirúrgico. Esqueleto torácico sin lesiones.
IMPRESIÓN: Atelectasias subsegmentarias bibasales. Leve neumomediastino, posiblemente en un contexto posquirúrgico.